Hallazgos:
Pequeño traqueocele derecho de 5 mm. Opacidades cicatriciales en el lóbulo superior derecho con dilatación bronquial. Gruesa calcificación parenquimatosa secuelar de 10 mm. Nódulo calcificado en el segmento anterior de LSD de 6 mm. Nódulo calcificado de 11 mm. en el lóbulo inferior derecho. Nódulo calcificado en el segmento apico posterior del LSI de 7 mm. No se observan focos de consolidación pulmonar. Superficies pleurales normales. Grandes vasos de configuración y calibre conservado. Corazón de tamaño normal. Linfonodos mediastínicos sin alteración.

Impresión diagnóstica:
Alteraciones cicatriciales en el lóbulo superior derecho. Nódulos calcificados bilaterales benignos.